TC de tórax

Descripción de hallazgos:
Árbol traqueo-bronquial principal permeable. Múltiples focos bilaterales de aumento de la densidad en vidrio esmerilado asociado a retículo intra lobulillar, configurando patrón en empedrado. Leve enfisema paraseptal, con algunas bulas de hasta 22 mm. Derrame pleural laminar bilateral. Pericardio sin alteraciones. Corazón aumentado de tamaño. Válvula protésica mitral. Leve ateromatosis coronaria calcificada. Electrodos de marcapasos en aurícula y ventrículo derechos. Marcapasos en pared torácica anterior izquierda. Dilatación del tronco de arteria pulmonar hasta 35 mm.. Leve ateromatosis aortica y de tronco braquiocefálico, calcificada. Adenopatías mediastínicas multicompartimentales de hasta 17 mm. Esqueleto torácico sin lesiones traumáticas ni infiltrativas evidentes. Suturas de esternotomía continuas. Quiste hepático de hasta 42 mm y nódulo de 27 mm, de baja densidad (- 9 unidades) en la suprarenal izquierda.

Impresión:
Extensa alteración pulmonar multifocal, probablemente de etiología inflamatoria-infecciosa, asociado a signos de congestión pulmonar. Adenopatías mediastínicas. Importante cardiomegalia. Signos de hipertensión pulmonar.